Tomografía computada de tórax

Hallazgos:
Arbol traqueobronquial principal permeable. Grandes vasos mediastínicos de trayecto y calibre normal. Placas cálcicas parietales aórticas. Pulmones adecuadamente insuflados sin imágenes de condensación. Nódulo pulmonar en segmento ápico-posterior de lóbulo superior izquierdo de 5 mm. Nódulo pulmonar en el segmento posterior del lóbulo inferior derecho de 2 mm. Nódulo pulmonar en el segmento lateral del lóbulo inferior izquierdo de 2 mm. No se observan linfonodos mediastínicos aumentados de tamaño. No se observa derrame pleural ni neumotórax. Corazón de tamaño normal. No se observa derrame pericárdico.

Impresión:
Nódulos pulmonares de características indeterminadas.